Hallazgos: Aorta de calibre y trayecto conservado, mide 24 mm en su porción tubular, 24 mm en el arco aórtico y 20 mm en su porción descendente. No se identifican dilataciones focales, hematoma ni imágenes compatibles con disección. Presenta placas de ateroma hipodenso de superficie irregular, sin estenosis significativa, con algunas placas calcificadas. Se logra adecuada opacificación de la arteria pulmonar, sin identificar defectos de llene que sugieran tromboembolismo pulmonar. Diámetro del tronco de la arteria pulmonar conservado, mide 22 mm. Corazón aumentado de tamaño globalmente. Presenta una relación VD/VI mayor a 1. Se aprecia también un adelgazamiento focal de su pared hacia el ápex que altera la morfología del ventrículo izquierdo compatible con secuela de infarto. Calcificaciones parietales de las arterias coronarias. Artefactos por movimiento respiratorio. No se observan focos de condensación ni evidentes signos de edema pulmonar. Árbol traqueobronquial principal permeable. Derrame pleural bilateral moderado, mayor a derecha. Atelectasia casi completa del LID secundaria al derrame. No se observa linfonodos mediastínicos aumentados de tamaño. Linfonodo calcificado hiliar derecho y subcarinal. Tejido adiposo levemente aumentada de densidad por edema. Leve cantidad líquido libre intraabdominal. No se aprecia lesiones óseas traumáticas ni destructivas.
Impresión: Estudio sin evidencias de tromboembolismo pulmonar ni imágenes que sugieran disección aórtica. Moderado derrame pleural bilateral, mayor derecha. Cardiomegalia global. Secuelas de infarto a miocardio. Algunos signos de sobrecarga del ventrículo derecho Ateromatosis aortocoronaria. Atelectasia del LID en relación al derrame.